Hallazgos:
Árbol traqueo-bronquial principal permeable. No se observan focos de condensación ni nódulos sospechosos. Algunas áreas parcheadas en vidrio esmerilado, bilaterales configurando un patrón en mosaico, más evidente hacia los lóbulos inferiores. Bandas parenquimatosas de aspecto residual en el segmento posterior de LSD, segmento medial del LM, segmento basal posterior del LII y segmento lingular inferior. Superficies pleurales y pericardio sin alteraciones. Corazón de tamaño normal. Grandes vasos mediastínicos de trayecto y calibre normales. No se observa linfonodos mediastínicos aumentados de tamaño. Esqueleto torácico sin lesiones traumáticas ni destructivas.

Impresión:
Enfermedad pulmonar difusa con patrón en vidrio esmerilado, sin caracteres de especificidad.